TC de tórax
Hallazgos: Vía aérea principal permeable. No se observa focos de condensación. Ni nódulos pulmonares de carácter sospechoso. Tampoco derrame pleural. Grandes vasos mediastínicos permeables. Dilatación del tronco arteria pulmonar, mide 36 mm. Aorta de calibre normal, con placas de ateroma hipodensas en el origen de la arteria subclavia izquierda no significativas y calcificadas en aorta descendente. Corazón con leve aumento de tamaño relativo de las cámaras derechas. No se observa derrame pericárdico. No se observaron adenopatías. Sin lesiones óseas agresivas.
Impresión: Sin evidencia de diseminación torácica. Dilatación de la arteria pulmonar y leve dilatación de las cámaras cardíacas derechas, que podría estar en contexto de hipertensión pulmonar. Ateromatosis aórtica.